TC de tórax

Hallazgos:
Examen técnicamente adecuado, con buena opacificación de la arteria pulmonar y sus ramas. No se observan defectos de llene en el árbol arterial pulmonar compatibles con trombos. Tronco de la arteria pulmonar de 35 mm de diámetro. Aumento de calibre y arterias segmentarias. Cámaras cardiacas con relación VD/VI > 1, con tabique interventricular recto. Engrosamiento de la pared del VD. Placas calcificadas en arterias coronarias. Aorta de calibre conservado con escasas placas ateromatosas calcificadas en el arco aórtico, las ramas supra-aórticas y en la aorta descendente. No se identifican linfonodos aumentados de tamaño. Árbol traqueo-bronquial principal permeable. Nódulos centrolobulillares en vidrio esmerilado, de predominio en los lóbulos superiores, similar a estudios previos. Banda atelectásica basal derecha. No se identifica foco de condensación, derrame pleural ni neumotórax. Nódulo pulmonar sólido de 10 mm en el segmento anterior del lóbulo superior izquierdo, sin cambios. Superficies pleurales y pericardio sin alteraciones. Esqueleto torácico sin lesiones traumáticas ni infiltrativas evidentes.

Impresión diagnóstica:
Signos de hipertensión pulmonar crónica. Nódulo pulmonar sólido en el LSI, sin cambios. Resto del estudio sin cambios significativos.